Informe de TC de tórax

Descripción de hallazgos:
Árbol tráqueo-bronquial principal permeable. No se observa imágenes de condensación. Persisten los múltiples nódulos subpleurales y perilinfáticos de predominio en ambas bases, sin cambios. El nódulo lingular visualizado en examen previo, actualmente no se visualiza. No han aparecido nuevos nódulos. Supeficies pleurales y pericardio sin alteraciones. Corazón de tamaño normal. Grandes vasos mediastínicos de trayecto y calibre conservado. Reservorio en tejido celular subcutáneo supraclavicular derecho, con extremo distal en vena cava superior. No se observa linfonodos mediastínicos supraclaviculares ni axilares, aumentados de tamaño. No se observa lesiones óseas destructivas en esqueleto torácico. Calcificaciones dendrítiformes en las bases pulmonares sin cambios.

Impresión diagnóstica:
Resolución de un nódulo lingular, lo que plantea posible origen inflamatorio. Resto de nódulos subpleurales permanecen estables.